TOMOGRAFÍA COMPUTADA DE TÓRAX

HALLAZGOS:
Árbol tráqueo-bronquial principal permeable. No se observa focos de condensación ni nódulos de aspecto sospechoso. Bandas atelectásicas basales izquierdas, asociadas a elevación del hemidiafragma del mismo lado. Superficies pleurales y pericardio sin alteraciones. Corazón de tamaño normal. Grandes vasos mediastínicos de trayecto y calibre normales. Tronco de la arteria pulmonar de 24 mm de diámetro. Placas parietales calcificadas en el arco aórtico de origen de los troncos supraaórticos. No se observa linfonodos aumentados de tamaño. Esqueleto torácico sin lesiones destructivas. Engrosamiento sinovial pleural derecho, con algunas calcificaciones. Signos de esófago entero anastomosis, sin masas adyacentes.

IMPRESIÓN:
Sin signos de diseminación en el tórax de primario conocido. Ateromatosis aórtica.